TC de tórax
Hallazgos: Tráquea y bronquios principales permeables. No se observa focos de condensación. Bandas atelectásicas bibasales. Pequeño nódulo calcificado de 2 mm en el segmento anterior del LSD (imagen 85), benigno. Nódulo de 6 mm en el segmento medial del lóbulo medio (imagen 252). Nódulo de 6 mm en el segmento basal posterior del LII (imagen 262). No se observa engrosamientos ni derrame pleural. Corazón de tamaño normal. Masa sólida mediastínica anterior, polilobulada, lateralizada a izquierda, de 82 x 52 x 40 mm, produce abombamiento del contorno de la pleura mediastínica, más acentuado izquierda contacta la rama aorta ascendente, el arco aórtico y el tronco pulmonar, aparentemente sin invadirlos, presenta algunos nódulos sólidos satélite en el mediastino anterior Trombosis subtotal de la vena cava superior y completa de las venas yugular derecha, innominada y posiblemente de la subclavia izquierda proximal. Restantes grandes vasos del mediastino de calibre normal, permeables. Algunos linfonodos axilares izquierdo levemente aumentados de tamaño. Esqueleto torácico sin alteraciones significativas.
Impresión: Masa sólida del mediastino anterior aspecto neoplásico. Trombosis subtotal de la vena cava superior y completa de las venas yugular derecha, innominada y posiblemente de la subclavia izquierda proximal. Nódulos pulmonares bilaterales de naturaleza indeterminada.